Hallazgos:
Árbol traqueo-bronquial principal permeable. Pulmones bien insuflados, sin imágenes de condensación ni nódulos sospechosos. Escasas atelectasias lineales bibasales. Superficies pleurales y pericardio sin alteraciones, sin derrame. Corazón de tamaño normal. Grandes vasos mediastínicos de trayecto y calibre normales. No se observa linfonodos mediastínicos aumentados de tamaño. Esqueleto torácico sin lesiones traumáticas ni destructivas. Disminución difusa de la densidad hepática, compatible con esteatosis.

Impresión diagnóstica:
Examen sin evidencia de lesión traumática.